Descripción de hallazgos: Árbol tráqueo-bronquial principal permeable. No se observan evidentes bronquiectasias. Grandes vasos mediastínicos de trayecto y calibre normal. Tronco de arteria pulmonar de calibre normal, mide 25 mm. Opacidades en vidrio esmerilado de distribución peribronquial bilaterales, de predominio en segmento posterior del LSD, asociado a focos de condensación que comprometen los segmentos basales lateral y posterior del LID, el segmento basal posterior del LII y subpleural en el lóbulo medio. No se observa derrame pleural. No se observa linfonodos mediastínicos aumentados de tamaño. Corazón de tamaño normal. No se observa derrame pericárdico.
Impresión: Focos de condensación bilateral, compatibles con neumonía multifocal.